Tomografía computada de tórax

Descripción de hallazgos:
Árbol traqueo-bronquial principal permeable. Aumento de la densidad de plano graso posterior a la tráquea cervical caudal-tráquea toráxica superior, observando a este nivel imagen con densidad de partes blandas, de hasta 26 x 33mm, que se asocia a burbujas de gas en su espesor.No se logra identificar plano graso de clivaje con el segmento adyacente del esófago. Pulmones adecuadamente insuflados, sin imágenes de condensación. Focos en vidrio esmerilado de predominio posterior en relación al decúbito, asociado a engrosamiento del intersticio axial, sugerente de edema. Escasos focos de enfisema centrolobulillar Superficies pleurales y pericardio sin alteraciones. Corazón aumentado de tamaño. Grandes vasos mediastínicos de trayecto y calibre normales. La aorta ascendente mide 31 mm y el tronco de la arteria pulmonar 28 mm. Adenopatía precarinal derecha de 13 mm.. Hernia hiatal por deslizamiento.

Impresión:
El hallazgo descrito en relación a la tráquea es inespecífico, podría corresponder a traqueoceles complicados, otra posibilidad es un proceso expansivo.Considerar estudio con TC de cuello con contraste. Signos de congestión pulmonar. Cardiomegalia. Enfisema centrolobulillar. Adenopatía paratraqueal derecha.